Informe de TC de tórax

Hallazgos:
Árbol traqueo-bronquial principal permeable. Bandas parenquimatosas retráctiles y nódulos calcificados en ambos lóbulos superiores, de aspecto cicatricial, sin cambios. No se observa imágenes de condensación ni nódulos sospechosos. Superficies pleurales sin alteraciones. Dilatación de ambas aurículas, sin cambios. Pericardio fino. Grandes vasos mediastínicos de trayecto y calibre normales. Placas ateromatosas parcialmente calcificadas aórticas. No se observan linfonodos mediastínicos ni axilares aumentados de tamaño. Pequeños linfonodos mediastínicos calcificados. Esqueleto torácico sin lesiones de aspecto agresivo.

Impresión:
Sin evidencia de diseminación torácica. Resto sin cambios significativos.